Tomografía computada de tórax

Descripción de hallazgos:
Árbol traqueo bronquial principal permeable. Nódulo calcificado de 3 mm de diámetro en el segmento anterior del lóbulo superior derecho. Nódulo calcificado de 3 mm de diámetro en el segmento lateral del lóbulo medio. Cambios post quirúrgicos en mediastino (revascularización miocárdica). Cámaras cardiacas de tamaño normal. No se observa linfonodos mediastínicos aumentados de tamaño. Abundantes placas calcificadas en las paredes aórticas. No se observa derrame pleural.

Impresión diagnóstica:
Nodulos pulmones calcificados de aspecto benigno. No se observa evidencias de diseminación intra torácica de su enfermedad de base. Ateromatosis cálcica aórtica.